INFORME DE TC DE TÓRAX

HALLAZGOS:
Árbol tráqueo-bronquial principal permeable. No se observan imágenes de condensación. Pequeños nódulos pulmonares (2) periféricos menores de 3 mm el lóbulo medio y lóbulo superior izquierdo, que pudieran corresponder a fenómenos de impactación mucosa. Imagen quística lingular de 8 mm, sin cambios. No se observa derrame pleural. Grandes vasos mediastínicos de trayecto y calibre normales. Ateromatosis aórtica. Algunos linfonodos cervicales inferiores izquierdos, paratraqueales superiores e inferiores izquierdos, paraesofágicos y retrocrurales bilaterales de hasta 8 mm, que no han variado en número ni tamaño respecto a estudio previo. Corazón de tamaño normal. Nódulo tiroideo derecho de 7 mm, sin cambios.

IMPRESIÓN:
Examen sin variaciones significativas respecto a estudio de 2011.